TC de tórax
Hallazgos: Árbol tráqueo-bronquial principal permeable, con escaso contenido mucoso traqueal. Tubo traqueal con extremo a 39 mm de la carina. Tenues opacidades en vidrio esmerilado parcheadas en los lóbulos superiores, más acentuadas a izquierda. Atelectasia extensa del lóbulo inferior derecho. No se observa nódulos pulmonares mayores de 3 mm. Derrame pleural derecho de moderada cuantía, con densidad de líquido y derrame laminar izquierdo. No se observa linfonodos mediastínicos aumentados de tamaño. Linfonodos calcificados subcarinales. Corazón de tamaño normal. Grandes vasos mediastínicos de trayecto y calibre normal. Placas de ateroma, algunas calcificadas, en aorta, troncos supraaórticos y coronarias. Catéter venoso central subclavio izquierdo que alcanza la vena cava superior.
Impresión: Atelectasia del lóbulo inferior derecho. Opacidades parcheadas en vidrio esmerilado en lóbulos superiores, podrían tener origen inflamatorio. Derrame pleural derecho de moderada cuantía y laminar a izquierda. Ateromatosis aórtica, coronaria y de troncos supraaórticos.